Informe de TC de tórax

Hallazgos:
Vía aérea central permeable. Discreto engrosamiento de las paredes bronquiales. Pequeñas opacidades nodulares centrolobulillares en vidrio esmerilado de predominio lóbulos superiores. No se observan focos de condensación ni nódulos sospechosos. Superficies pleurales sin alteraciones. Corazón de tamaño normal. No se observa derrame pericárdico. Grandes vasos medias de trayecto y calibre normales. No se observa adenopatías mediastínicas. Tiroides de tamaño normal, con algunos nódulos hipodensos aislados menores de 4 mm. No se observa lesiones óseas de aspecto agresivo.

Impresión diagnóstica:
Signos de bronquiolitis respiratoria asociada al hábito tabáquico. Nódulos tiroideos bilaterales.